Informe de TC de tórax
Hallazgos: Árbol traqueo-bronquial principal permeable. Grandes vasos mediastínicos de trayecto y calibre normales. Ateromatosis cálcica de tronco braquiocefálico, arco aórtico y aorta descendente. Persiste ganglio paratraqueal izquierdo aumentado de tamaño, mide 14 mm. No se observan imágenes de condensación ni nódulos. Superficies pleurales y pericardio sin alteraciones. Corazón de tamaño normal. Esqueleto torácico sin lesiones traumáticas ni infiltrativas evidentes. Espondilosis dorsal. Reservorio de quimioterapia en vena yugular derecha con extremo distal en VCS.
Impresión: Adenopatía paratraqueal izquierda sin cambios.